Tomografía computada de tórax
Hallazgos: Examen técnicamente adecuado, con buena opacificación de la arteria pulmonar y sus ramas. Se identifican múltiples defectos de llene compatibles con trombos comprometiendo el segmento superior, basal medio, anterior, lateral y posterior del lóbulo inferior derecho, y bifurcación de las arterias lingulares. Dudosos defectos de llene en segmentos basal anteromedial y lateral del LII. Tronco de la arteria pulmonar de 23 mm de diámetro. Cámaras cardiacas de tamaño conservado, con relación VD/VI < 1. Grandes vasos mediastínicos sin alteraciones. No se observan linfonodos mediastínicos aumentados de tamaño. Superficies pleurales y pericardio sin alteraciones. Árbol traqueo-bronquial principal permeable. Pequeñas bandas atelectásicas basales derechas No se identifican nódulos sospechosos. Esqueleto torácico sin lesiones traumáticas ni infiltrativas evidentes.
Impresión: Signos de tromboembolismo pulmonar multisegmentario sin signos de sobrecarga cardíaca. Bandas atelectásicas basales derechas.